Tomografía computada de tórax

Descripción de hallazgos:
Árbol tráqueo-bronquial principal permeable. Grandes vasos mediastínicos de trayecto y calibre normal. Placas ateromatosas calcificadas en arco aórtico. Pulmones bien insuflados, sin imágenes de condensación. En el parenquima pulmonar se ve multiples nódulos, los de mayor tamaño corresponden a dos nódulos de 10 y 6mm en segmento basal medial del LID, de 7mm en el segmento superior de LID, y de 10 mm en el segmento superior del LII ( subpleural). Estos nódulos no estaban presentes en el estudio previo. Opacidades lineales en base pulmonar izquierda. No se observa derrame pleural. Adenopatía de 10 mm. en tejido adiposo epipericardico. Corazón de tamaño normal. Derrame pericardico laminar. Hernia hiatal por deslizamiento.

Impresión:
Múltiples nódulos pulmonares y adenopatía epipericardica compatibles con implantes secundarios. Opacidades lineales en base pulmonar izquierda, de aspecto secuelar. Ateromatosis calcica del arco aórtico. Hernia hiatal por deslizamiento.